Tomografía computada de tórax
Hallazgos: Tráquea y bronquios principales permeables. Pequeños focos de opacidad en vidrio esmerilado bilaterales asociados a engrosamiento del intersticio en segmentos anterior del lóbulo superior izquierdo, superior y basal lateral del lóbulo inferior derecho y uno más tenue en la língula. Se asocian pequeñas opacidad nodulares mal definidas, con las de mayor tamaño de hasta 8 mm (imagen 170) en el segmento superior del lóbulo inferior derecho. Pequeño nódulo pulmonar de 4 mm en el segmento basal posterior del lóbulo inferior derecho, sin cambios. Pequeño nódulo pulmonar de 2 mm (imagen 123) en lóbulo superior derecho. Grandes vasos mediastínicos de calibre y trayecto conservados. Tenues placas cálcicas en arteria subclavia izquierda y en cayado aórtico. Superficies pleurales y pericardio sin alteraciones significativas. Corazón de tamaño normal. No se identifican linfonodos mediastínicos aumentados de tamaño. Esqueleto torácico sin lesiones de aspecto infiltrativo ni destructivo evidentes. Cambios degenerativos en columna dorsal y algunas calcificaciones de las partes blandas adyacentes a las articulaciones glenohumerales. Pequeña hernia hiatal por deslizamiento.
Impresión: Pequeños focos en vidrio esmerilado bilaterales y algunas opacidades nodulares en segmento superior del lóbulo inferior derecho, de aspecto inflamatorio infeccioso. Pequeño nódulo pulmonar basal derecho, sin cambios. Mínima ateromatosis aórtica. Pequeña hernia hiatal.